Informe de TC de tórax
Hallazgos: Mínima calcificación de la raíz aórtica. La aorta ascendente es de calibre conservado, alcanzando 36 mm, presenta calcificación leve. El arco aórtico de calibre normal, con calcificación leve, también presente los tronco supraaórticos. Aorta descendente tortuosa, de calibre conservado y con calcificación leve. Calcificación severa de los tres vasos coronarios, cardiomegalia. Pericardio fino, sin derrame. Esternotomía con consolidación ósea madura y de alambres indemnes, la primera asa de alambre en contacto directo con el tronco venoso izquierdo, no se observa contacto directo de otras estructuras vasculares mediastínicas con la pared posterior del esternón a nivel de la línea media, solo un contacto parcial de la pared libre del ventrículo derecho con la mitad izquierda del esternón a nivel de la última asa de alambre hacia caudal. No observo adenopatías mediastínicas. Ganglios de menos de 10 mm en ubicación paratraqueal y subcarinal. Traquea y bronquios principales permeables. Enfisema pulmonar leve, de distribución preferente en lóbulos superiores. Algunas bulas subpleurales hacia los lóbulos inferiores, donde hay también leve fibrosis cortical. Escasos nódulos pulmonares de menos de 5 mm en ambos campos pulmonares de aspecto indeterminado. Fina banda atelectásica en lóbulo superior izquierdo.
Impresión diagnóstica: Control previo a re-cirugía de revascularización miocárdica que muestra calcificación leve de la aorta torácica, contacto retroesternal del tronco venoso izquierdo